TC de tórax

Hallazgos:
Nódulo periférico de 6 mm de diámetro en el segmento medial del lóbulo medio. Nódulo de 5 mm de diámetro en el segmento basal lateral del lóbulo inferior izquierdo. Nódulo de 3 mm de diámetro en el segmento apico posterior del lóbulo superior izquierdo. Bandas lineales de aspecto cicatricial en el segmento apico posterior del lóbulo superior izquierdo. Arbol traqueo bronquial principal permeable. Gruesos osteofitos antero laterales derechos en cuerpos vertebrales dorsales generando fenómenos de atelectasia compresiva y fibrosis en el parénquima pulmonar adyacente. Los grandes vasos mediastínicos no presentan alteraciones salvo algunas placas calcificadas en las paredes aórticas. No se observa linfonodos mediastínicos aumentados de tamaño. Cámaras cardiacas de tamaño dentro de rangos normales.

Impresión diagnóstica:
Lesiones cicatriciales en el lóbulo superior izquierdo. Pequeños nódulos pulmonares bilaterales de naturaleza indeterminada.